TC de tórax
Antecedentes: Nuevo intersticial no específica: Cuenta con tomografía computada previa para comparar
Hallazgos: Tráquea y bronquios principales permeables. Persisten las densidades reticulares intra lobulillares de distribución cortical y predominante en lóbulos inferiores con algunas bronquiolectasias por tracción como signo de fibrosis, sin cambios significativos. No ha aparecido panal. Se aprecia un tenue componente en vidrio esmerilado con patrón en mosaico, también predominante en lóbulos inferiores y algunas densidades centrolobulillares. Pequeños nódulos pulmonares bilaterales sin cambios. No se observa derrame pleural. Estructuras vasculares mediastínicas de calibre normales. Escasas placas calcificadas en las paredes aórticas. Corazón de tamaño normal. Pericardio fino.
Impresión: Enfermedad pulmonar difusa fibrosante estable. Por la presencia de vidrio esmerilado y densidades centrolobulillares, se sugiere considerar la posibilidad de neumonitis por hipersensibilidad.